Informe de TC de tórax
Descripción de hallazgos: Se logra adecuada opacificación de la arteria pulmonar, la que es de calibre normal, a nivel de su tronco principal. No se observa defecto de llene endoluminales sugerentes de trombos. Ascenso del hemidiafragma derecho. El árbol tráqueo bronquial principal se observa permeable. Los pulmones adecuadamente insuflados. No observo focos de condensación pulmonar ni nódulos. Bandas atelectásicas basales bilaterales. No hay signos de derrame pleural ni pericárdico. No hay evidencias de neumotórax. Los grandes vasos mediastínicos de configuración habitual. Aorta permeable, sin evidencias de disección No se observa linfonodos mediastínicos aumentados de tamaño. Corazón de tamaño normal. Catéter de quimioterapia subclavio izquierdo con su extremo distal a nivel de la vena cava superior. Reservorio de quimioterapia en la pared torácica a izquierda.
Impresión diagnóstica: Examen negativo para tromboembolismo pulmonar.